Informe de TC de tórax

Hallazgos:
Árbol traqueo bronquial principal permeable. Bandas atelectásicas subsegmentarias en ambos lóbulos inferiores y en la língula. Dos pequeños nódulos periféricos en el lóbulo superior derecho (imagen 62) y en el lóbulo medio (imagen 98) subpleural de 2 mm. Corazón de tamaño normal. Superficie pericárdica sin alteraciones. Grandes vasos mediastínicos de calibre normal. El tronco de la arteria pulmonar mide 24 mm. Ateromatosis de la aorta torácica y de troncos supraaórticos. Vena cava superior izquierda persistente drenando en el seno coronario. No se observa vena innominada. Linfonodo paratraqueal inferior derecho de 12 mm en el eje menor. Fractura por insuficiencia de cuerpo vertebral de T5, con adecuado alineamiento del muro posterior, no asociada a componente de partes blandas. Discopatía y espondilosis dorsal multisegmentaria.

Impresión:
Adenopatía paratraqueal inferior derecha. Pequeños nódulos pulmonares derechos de naturaleza indeterminada. Vena cava superior izquierda persistente. Fractura por insuficiencia de cuerpo vertebral de T5. Ateromatosis aórtica y de troncos supraaórticos.